Tomografía computada de tórax
Hallazgos: Árbol traqueobronquial principal permeable. Tubo endotraqueal a 24 mm de la carina. Persisten condensación y atelectasia de los lóbulos inferiores y segmento posterior del lóbulo superior derecho, con leve mayor compromiso del lóbulo inferior izquierdo respecto a estudio previo. Imágenes de relleno alveolar nodulares y opacidades en vidrio esmerilado en lóbulo superior derecho. Leve neumotórax derecho, no visible en estudio previo. Tubo de pleurostomía con extremo distal intracisural mayor a derecha. Derrame pleural izquierdo leve. Cámaras cardíacas de tamaño normal. Grandes vasos mediastínicos de calibre conservado. Catéter venoso central yugular derecho con extremo distal en aurícula derecha. Linfonodos mediastínicos de tamaño normal. Persisten linfonodos hiliares derechos levemente aumentados de tamaño. Mínimo enfisema de partes blandas de la pared torácica lateral derecha. Sonda enteral con su extremo distal en abdomen.
Impresión diagnóstica: Leve neumotórax derecho. Condensación y atelectasia parcial de lóbulos inferiores y lóbulo superior derecho. Leve derrame pleural izquierdo.